Informe de TC de tórax

Hallazgos:
Vía aérea principal permeable. Algunas bronquiectasias cilíndricas en língula, lóbulo medio y lóbulos inferiores. No se observa focos de condensación ni nódulos pulmonares de carácter sospechoso. Tampoco derrame pleural. Grandes vasos mediastínicos permeables y de calibre normal, con placas de ateroma calcificadas parietales en aorta y origen de los troncos supraaórticos. Corazón de tamaño normal. Calcificaciones en el anillo mitral y plano valvular aórtico. No se observa derrame pericárdico. Calcificaciones coronarias. Tampoco se identificaron adenopatías. No se observa lesiones óseas de carácter infiltrativo. Múltiples imágenes quísticas transforaminales en columna dorsal media e inferior bilaterales, sin alteración del tejido adiposo adyacente ni erosión ósea, algunas con morfología "en reloj de arena".

Impresión:
Bronquiectasias bilaterales. Ateromatosis aortocoronaria. Imágenes quísticas transforaminales dorsales bilaterales, de aspecto no agresivo, posiblemente tumores de las vainas neurales.